Tomografía computada de tórax
Hallazgos: Examen con limitaciones por artefacto de movimiento respiratorio. Tráquea y bronquios centrales permeables. Opacidades peribronquiales de relleno alveolar en ambos campos pulmonares. Atelectasia pasiva de la base izquierda. Derrame pleural izquierdo de leve cuantía. Corazón de tamaño normal, signos de cirugía de re-vascularización miocárdica. Aorta torácica moderadamente calcificada, sin aparente disección. Arteria pulmonar de calibre normal. No hay alteraciones pericárdicas. No se observa neumotórax. Esófago torácico con una sonda en su interior que llega hasta al abdomen a nivel gástrico. Catéter de hemodiálisis por vía yugular interna izquierda, con extremo distal a nivel de la vena cava superior. Cambios postquirúrgicos en la región axilar derecha caracterizado por colecciones de liquido hiperdenso posiblemente con componente hemático, burbujas de gas, y una prótesis vascular conectada a la arteria axilar, la cual se ve permeable, inmediatamente distal a la anastomosis hay una placa ateromatosa que estenosa el lumen de este vaso (arteria axilar) en aproximadamente un 50% el trayecto de la subclavia derecha se ve permeable al igual que la subclavia izquierda y las carótidas proximales. En los cortes abdominales altos se advierte algunas áreas de hipoperfusión del parénquima hepático, e hipodensidad de ambos riñones.
Impresión diagnóstica: Cambios postquirurgicos en region axilar derecha. Areas de hipoperfusion hepaticas y renales. Derrame pleural izquierdo leve. Condensacion pulmonar multifocal bilateral.